Hallazgos: Traqueal y bronquios fuentes permeables. Signos de neumonectomía izquierda. No se observa alteraciones del muñón bronquial izquierdo. Pulmón derecho trasplantado sin imágenes de condensación ni nódulos de carácter sospechoso. Presenta algunas bulas en el segmento apical del lóbulo superior derecho, que se encuentra herniado hacia el hemitórax izquierdo, la mayor de 29 mm. Se ha resuelto el neumotórax izquierdo. No se observa derrame pleural. Grandes vasos mediastínicos de calibre conservado. Corazón de tamaño normal. No se observa derrame pericárdico. Tampoco se observa adenopatías. Esqueleto torácico sin lesiones infiltrativas. Deformidad de la caja torácica, por menor volumen del hemitórax izquierdo e incurvación escoliótica de columna dorsal de convexidad derecha. Alambres de esternotomía continuos.
Impresión: Resolución del neumotórax izquierdo. Bulas del lóbulo superior derecho del pulmón trasplantado, según lo descrito.